Descripción de hallazgos: Se observa un defecto de llene central en rama subsegmentaria basal posterior derecha asociado a aumento del calibre, no presente en estudio previo. Arteria pulmonar a nivel de la bifurcación aumentada de calibre, mide 32 mm. Cámaras cardiacas de tamaño normal, sin desviación del septo y con relación VD/VI menor a 1. Restantes grandes vasos mediastínicos de trayecto y calibre normal. Leve calcificación coronaria. Árbol tráqueo-bronquial principal permeable. Pulmones hipoinsuflados, sin imágenes de condensación. Atelectasias subsegmentarias bibasales. No se identifican masas ni nódulos sospechosos. No se observa derrame pleural. No se observa linfonodos mediastínicos aumentados de tamaño. Esqueleto torácico sin lesiones traumáticas ni infiltrativas evidentes. Nódulo tiroideo derecho.
Impresión: Hallazgos compatibles con tromboembolismo pulmonar de rama subsegmentaria para lóbulo inferior derecho, sin signos de sobrecarga derecha. Dilatación de la arteria pulmonar. Atelectasias subsegmentarias bibasales. Resto sin cambios.